Informe de TC de tórax

Descripción de hallazgos:
Árbol traqueo bronquial principal permeable. Pulmones adecuadamente insuflados, sin imágenes de condensación. Leve incremento de tamaño de algunos de los nódulos pulmonares sólidos, por ejemplo: dos ubicados en el segmento apicoposterior del LSI que en examen previo casi no eran perceptibles, actualmente miden 2 y 3 mm (imágenes 54 y 57), otro en el segmento medial del LM de 7 mm (imagen 152), uno en segmento superior del LII adosado a la cisura (imagen 138) y uno de mayor tamaño en segmento basal medial del lóbulo inferior derecho que mide 9 mm (imagen 299). El resto de los nódulos pulmonares no han variado significativamente de tamaño. No se observa derrame pleural ni pericárdico. Corazón de tamaño normal. Grandes vasos mediastínicos de calibre y trayecto normales. Reservorio de quimioterapia en región pectoral derecha, con extremo distal del catéter en vena cava superior. No se observan linfonodos mediastínicos ni axilares. Se han hecho evidentes dos pequeñas adenopatías en cadena mamaria interna derecha, que miden hasta 7 mm. Esqueleto torácico sin lesiones traumáticas ni infiltrativas. Pequeño nódulo denso de 7 mm en tejido mamario izquierdo, sin cambios.

Impresión:
Leve aumento de tamaño de algunos nódulos pulmonares bilaterales, de aspecto sospechoso dado antecedentes de neoplasia. Adenopatías en cadena mamaria interna derecha, indeterminadas.